Informe de TC de tórax

Hallazgos:
Árbol tráqueo-bronquial principal permeable. Grandes vasos mediastínicos de trayecto y calibre normal. Pulmones bien insuflados, sin imágenes de condensación. Pequeño nódulo calcificado ubicado en el segmento anterior del LSD, de 2.5 mm, de aspecto benigno. No se observa derrame pleural. No se observa linfonodos mediastínicos aumentados de tamaño. Corazón de tamaño normal. Burbuja de gas adyacente a la articulación esterno-clavicular izquierda, probablemente en el contexto de cambios degenerativos. En abdomen visible, se observa vesícula biliar con cálculos en su interior. Pequeño granuloma calcificado en el segmento V del hígado.

Impresión:
Micronódulo calcificado derecho, de aspecto benigno. Colelitiasis.